Informe de TC de tórax

Hallazgos:
La masa del lóbulo superior derecho Ha disminuido de tamaño, actualmente mide 5,6 x 4,6 cm, persiste con densidad tomográfica heterogénea, hay signos de adherencia o invasión al tejido adiposo mediastínico. La segunda masa ubicada en el segmento anterior del lóbulo superior derecho, con calcificaciones, persiste de similar tamaño y característica que en el estudio previo, de modo que actualmente mide 3,1 x 2,2 cm. No observo nuevos nódulos o masas. Persisten nódulos parcialmente calcificados en lóbulo superior izquierdo, comprometiendo segmento anterior y ápico posterior y nódulo de similares características sub pleurales en segmento basal posterior de lóbulo inferior izquierdo, que probablemente correspondan a granulomas calcificados. No observo derrame pleural. No observo adenopatías mediastínicas. Abundante enfisema paraseptal con formación de bulas en lóbulos superiores. Aorta y arteria pulmonar de calibre normal. Corazón de tamaño normal. No hay derrame, ni engrosamiento del pericardio.

Impresión diagnóstica:
Control de lesión neoplásica broncogénica, con disminución de tamaño de la lesión primaria con respecto al estudio previo. Neumotórax derecho de moderada cuantía. Enfisema pulmonar.